Descripción de hallazgos: Se compara con Tac previo del 10/11/2010. El foco de condensación periférico de la língula ha desaparecido, persistiendo algunas densidades lineales y articulares residuales. Los nódulos pulmonares de naturaleza indeterminada no han variado de tamaño. No se han agregado nuevos nódulos pulmonares. También se aprecia disminución de las densidades centro lobulillares descritas en examen previo en relación al lóbulo medio, que sugerían un cuadro infeccioso. En todos los lóbulos pulmonares se observa dilatación cilíndrica de algunas estructuras bronquiales, algunas de ellas con impactación mucosa. Las estructuras vasculares mediastínicas no presentan alteraciones. Cámaras cardiacas de tamaño normal. Algunas calcificaciones aisladas en el plano de la válvula aórtica.
Impresión: Enfermedad vía aérea caracterizada por bronquiectasias cilíndricas. Pequeños nódulos pulmonares de naturaleza indeterminada estables en tamaño.